Hallazgos: Aorta torácica de calibre normal en todos sus segmentos, sin calcificaciones en las paredes. La aorta ascendente mide 30 mm en segmento proximal y 30 mm la aorta ascendente distal. Pequeña calcificación en porción sinusal aórtica. Configuración habitual de los tronco vasculares supraaórticos, que se observan de calibre conservado, sin alteraciones parietales significativas. Extensas placas de ateroma calcificadas en vasos coronarios. Corazón de tamaño normal. Pericardio de grosor normal, sin derrame. Distancia del borde posterior del esternón al VD de 10 mm y al pericardio de 7mm. Tronco de la arteria pulmonar de calibre normal, mide 29 mm. Tráquea y bronquios de calibre normal, permeables. No se identifican focos de condensación. Nódulo en vidrio esmerilado con área sólida en segmento basal lateral - superior del lóbulo inferior derecho., sin cambios. Superficies pleurales sin alteraciones. No se observan adenopatías mediastínicas. No identifican lesiones óseas destructivas en esqueleto torácico. Cambios degenerativos de la columna dorsal.
Impresión: Mínima ateromatosis aórtica. Enfermedad ateromatosa de vasos coronarios. Nódulo mixto en lóbulo inferior derecho sin cambios. Se sugiere controlar en 3 a 6 meses.